Tomografía computada de tórax

Hallazgos:
Tráquea y bronquios principales permeables. Pulmones poco insuflados con banda de atelectasia en ambos campos de predominio en las bases. Extensa opacidades lobulillares en vidrio esmerilado que predominan en lóbulos superiores. Leve aumento de tamaño de ganglios mediastínicos en la región supra aórtica, hasta 8 mm. Derrame pleural bilateral de escasa cuantía. Corazón de calibre normal. Tronco de arteria pulmonar dilatado a 32 mm. Ganglios calcificados en el hilio pulmonar izquierdo.

Impresión:
Extensas opacidades en vidrio esmerilado de predominio en lóbulos superiores, probablemente de origen inflamatorio infeccioso. Leve derrame pleural. Aumento de calibre de arteria pulmonar sugerente de hipertensión pulmonar.